INFORME DE TC DE TÓRAX
DESCRIPCIÓN DE HALLAZGOS: Vía aérea principal permeable. No se observan focos de condensación. Nódulo de 5 mm en el segmento lateral del LM, adyacente a la cisura menor (imagen 162). Superficies pleurales lisas. No se observa derrame pleural. Corazón de tamaño normal. Grandes vasos del mediastino de calibre normal, permeables. Linfonodos mediastínicos de tamaño normal. En la región paratraqueal posterior izquierda se observa un nódulo de 6 mm que capta ávidamente medio de contraste. Anterior a este último se observa un nódulo de 2 mm hiperdenso. Esqueleto torácico sin alteraciones significativas.
IMPRESIÓN DIAGNÓSTICA: Pequeños nódulos paratraqueales izquierdos hiperdensos, que pueden corresponder a recidiva ganglionar de su enfermedad. Nódulo pulmonar derecho de naturaleza indeterminada, posiblemente un linfonodo intrapulmonar.